TC de tórax
Hallazgos: En el territorio vascular pulmonar no se observan defectos de llene que sugieran tromboembolismo. El tronco de la arteria pulmonar mide 3,3 cm. La relación ventrículo derecho- ventrículo izquierdo es menor de 1. Corazón aumentado de tamaño a expensas de las cavidades izquierdas. En el parénquima pulmonar no se observan focos de condensación. Superficies pleurales normales. Linfonodos hiliares y mediastínicos de tamaño normal.
Impresión: Corazón aumentado de tamaño. Aumento de calibre de la arteria pulmonar sugerente de hipertensión.